Tomografía computada de tórax
Hallazgos: Ha aumentado de tamaño la condensación del lóbulo superior derecho, observándose además compromiso de la totalidad del lóbulo inferior derecho y aparición de derrame pleural en este lado, cuya distribución sugiere algún grado de loculación. También han aparecido focos de relleno alveolar en el lóbulo inferior izquierdo. Las adenopatías mediastínicas han aumentado de tamaño, probablemente reactivas. La imagen de trombo preexistente en el segmento anterior del lóbulo superior izquierdo ha disminuido. No han aparecido nuevas imágenes de trombo en el lecho vascular arterial pulmonar. Dilatación del tronco de la arteria pulmonar sin variaciones. Aumento de tamaño de las cámaras cardíacas derechas, también sin cambios, con respecto a tomografía previa.